TC de tórax
Antecedentes: EPD. Obs hemoptisis.
Hallazgos: Tráquea y bronquios permeables. Engrosamiento bronquial en el lóbulo medio y los lóbulos inferiores. Extensas lesiones cavitadas, algunas de ellas confluentes que comprometen el tercio medio e inferior de ambos pulmones asociado a leve retracción de estructuras broncovasculares. Estas lesiones presentan distintos tamaños y algunas de ellas tienen pared gruesa e irregular. Los bronquios adyacentes se visualizan levemente dilatados y con engrosamiento de sus paredes de contorno liso. Algunos bronquios se observan comunicados con las cavitaciones. Las áreas de condensación pulmonar están en íntima relación con las cavitaciones y se observan algunas calcificaciones parenquimatosas de hasta 7 mm en el lóbulo medio y el lóbulo inferior derecho. En el lóbulo medio se identifican algunos nódulos pequeños en relación a los focos de condensación y cavitación descritos. También existen nódulos de mayor tamaño, de hasta 10 mm. En las regiones superiores pulmonares se observan escasas alteraciones solo una pequeña opacidad superior derecha de aspecto nodular. Leve engrosamiento pleural. No se observa derrame. Aorta torácica y arteria pulmonar de calibre conservado. Placas de calcio la pared aórtica y arterias coronarias. Corazón de tamaño normal. No se observan adenopatías hiliares o mediastínicas. Glándula tiroides levemente aumentada de volumen. Linfonodos cervicales inferiores y axilares normales. Fractura costal derecha con signos de consolidación. Fractura por aplastamiento de T7 y disminución de altura de la plataforma superior de T5. Esteatosis hepática.
Impresión: Extensa enfermedad pulmonar excavada, con signos de cronicidad, que plantean el diagnóstico diferencial entre un compromiso infeccioso poco habitual eventualmente micobacteriano, vasculitis y una manifestación atípica de neumonia organizada. Una enfermedad neoplásica parece poco probable.